Tomografía computada de tórax

Hallazgos:
Examen técnicamente adecuado, con buena opacificación de la arteria pulmonar y sus ramas. No se observan defectos de llene en el árbol arterial pulmonar compatibles con trombos. Tronco de la arteria pulmonar de 25 mm de diámetro. Cardiomegalia leve, con relación VD/VI < 1. Grandes vasos mediastínicos sin alteraciones. Ateromatosis cálcica de aorta torácica. No se observan linfonodos mediastínicos aumentados de tamaño. Derrame pleural moderado a severo a derecha y leve a izquierda. Leve derrame pericárdico. Árbol traqueo-bronquial principal permeable. Atelectasia del lóbulo inferior derecho. Septos interlobulillares engrosados, de forma bilateral y difusa, de contornos lisos. No se identifican otras imágenes de condensación ni nódulos sospechosos. Hipercifosis dorsal. Cambios degenerativos de la columna dorsal.

Impresión diagnóstica:
Examen sin evidencias de tromboembolismo pulmonar. Engrosamiento septal bilateral, asociado a derrame pleural bilateral, mayor a derecha y cardiomegalia leve, sugerente de edema pulmonar. Atelectasia del lóbulo inferior derecho. Ateromatosis cálcica aortica.